Informe de TC de tórax

Hallazgos:
Árbol traqueo-bronquial principal permeable. Campos pulmonares sin imágenes de condensación. Nódulo de 7 mm paracisural en el lóbulo medio (imagen 77). Superficies pleurales y pericardio sin alteraciones. Corazón de tamaño normal. Grandes vasos mediastínicos de trayecto y calibre normales. Linfonodos paracardíaco derecho de 6 mm e hiliares bilaterales de hasta 8 mm, inespecíficos. Esqueleto torácico sin lesiones traumáticas ni infiltrativas evidentes. Pequeño nódulo hipodenso de 5 mm en lóbulo tiroideo derecho.

Impresión diagnóstica:
Examen sin hallazgos significativos.